Hallazgos:
Tráquea y bronquios principales permeables. Grandes vasos mediastínicos de trayecto y calibre normal. Gruesas calcificaciones en el plano valvular aórtico. Pulmones bien insuflados, sin imágenes de condensación. Enfermedad pulmonar difusa caracterizada por densidades reticulares intralobulillares con bronquiolectasias por tracción, de distribución cortical y con gradiente cráneo caudal. Nódulo sólido de 5 mm en el segmento basal anterior del lóbulo inferior derecho. Nódulo sólido de 5 mm en el segmento lingular inferior.. No se observa derrame pleural. No se observa linfonodos mediastínicos aumentados de tamaño. Corazón de tamaño normal.

Impresión:
Enfermedad pulmonar difusa compatible con NSIP fibrosa o UIP. Pequeños nodulos pulmonares de naturaleza indeterminada.